Informe de TC de tórax
Descripción de hallazgos: Examen técnicamente adecuado, con buena opacificación de la arteria pulmonar y sus ramas. No se observan defectos de llene en el árbol arterial pulmonar compatibles con trombos. Tronco de la arteria pulmonar de 23 mm de diámetro. Cámaras cardiacas de tamaño conservado, con relación VD/VI < 1. Pericardio sin alteraciones. Grandes vasos mediastínicos sin alteraciones. Extensas placas de ateroma mixtas de la aorta torácica. Trombo excentrico de aspecto blando. Calcificaciones arterias coronarias. Esclerosis cálcica de la válvula aórtica. Adenopatía paratraqueal derecha de 11 mm. No se identifican adenopatías hiliares. Derrame pleural bilateral, algo mayor a derecha. Árbol traqueo-bronquial principal permeable. Foco de condensación-atelectasia del lóbulo inferior derecho. Atelectasia pasiva basal posterior izquierda. Nódulo pulmonar en el segmento apical del lóbulo superior derecho, de 6 mm (imagen 72). Banda atelectásica en la língula. Secuelas de fracturas costales múltiples a derecha. No se identifican lesiones óseas de aspecto agresivo.
Impresión: Examen sin evidencias de tromboembolismo pulmonar. Foco de condensación-atelectasia basal inferior derecho. Derrame pleural bilateral, algo mayor a derecha. Nódulo pulmonar apical derecho, indeterminado. Extensa ateromatosis aórtica. Calcificaciones de arterias coronarias y de la válvula aórtica. Secuelas de fracturas costales antiguas.